TC de tórax

Hallazgos:
Tubo traqueal con su extremo a 20 mm. de la carina. Vía venosa yugular derecha con su extremo en vena cava superior. Sonda enteral con su extremo en estómago. Traquea con algunas secreciones en su lumen. No se observan condensaciones ni nódulos pulmonares. No se identifica derrame pleural ni neumotórax. Atelectasias subsegmentarias bibasales. Corazón de tamaño normal. Pericardio sin alteraciones. Grandes vasos mediastínicos de trayecto y calibre normal. El tronco de la arteria pulmonar mide 26 mm. Placas de ateroma calcificados en aorta y ramas supra aórticas. No se identifica linfonodos mediastínicos aumentados de tamaño. Esqueleto óseo sin lesiones destructivas.

Impresión:
Atelectasias subsegmentarias bibasales. Arterioesclerosis aórtica y de ramas principales.